Descripción de hallazgos:
Árbol traqueo-bronquial principal permeable. Pulmones adecuadamente insuflados, sin imágenes de condensación. Nódulo pulmonar sólido de 6 mm de morfología poligonal, en el segmento lateral del LM (imagen 171), que puede corresponder a un linfonodo intrapulmonar. Superficies pleurales y pericardio sin alteraciones. Corazón de tamaño normal. Grandes vasos mediastínicos de trayecto y calibre normales. Leve ateromatosis cálcica aórtica. No se observan linfonodos mediastínicos ni axilares aumentados de tamaño. Esqueleto torácico sin lesiones infiltrativas evidentes. Pequeñas imágenes líticas en cuerpos vertebrales de T2 y T9, de 4 mm, inespecíficas y difíciles de caracterizar por su pequeño tamaño. Aumento de tamaño de la glándula tiroidea, con nódulos tiroideos de hasta 15 mm.

Impresión:
Estudio sin evidencia de diseminación pulmonar. Ateromatosis aórtica. Pequeñas imágenes líticas en cuerpos vertebrales, inespecíficas. Bocio multinodular.